TOMOGRAFÍA COMPUTADA DE TÓRAX
HALLAZGOS: Adecuada opacificación del tronco pulmonar y sus ramas, sin identificarse un defectos de llenado. Tronco de la arteria pulmonar mide 26 mm. Aorta torácica de calibre normal, con placas de ateroma calcificadas. Corazón de tamaño normal. Calcificaciones coronarias. Leve derrame pericárdico. Tráquea y bronquios principales permeables. Aumento de extensión de los focos de consolidación y de vidrio esmerilado del lóbulo medio y superiores. Algunas opacidades pulmonares de los lóbulos inferiores han disminuido de densidad, sin embargo ha aumentado su extensión. El compromiso pulmonar es menor de 20% del volumen. Leve enfisema paraseptal estable. Superficies pleurales sin alteraciones. No se observan linfonodos aumentados de tamaño. Esqueleto tóracico sin lesiones traumáticas ni destructivas. Pequeña hernia hiatal con ascenso del fondo gástrico. Tiroides levemente aumentada de tamaño. Esteatosis hepática. Colecistolitiasis.
IMPRESIÓN: Sin signos de tromboembolismo pulmonar. Aumento de la extensión de las opacidades pulmonares bilaterales. Leve derrame pericárdico, sin cambios. Resto sin variaciones.